Tomografía computada de tórax

Descripción de hallazgos:
Artefacto por movimiento respiratorio, que disminuye la calidad de imagen. Adquisición en espiración. Vía aérea principal permeable. Tubo endotraqueal con extremo distal más 56 mm de la carina. No se observa focos de condensación. Se han resuelto las atelectasias de los lóbulos inferiores. Múltiples nódulos pulmonares sólidos ya conocidos, sin cambios respecto a estudio previo. No se observa derrame pleural. Tronco de arteria pulmonar aumentada de calibre, mide 32 mm. Aorta de calibre conservado. Corazón aumentado de tamaño a expensas de cavidades izquierdas. Pericardio sin alteraciones. No se observa linfonodos mediastínicos mayores de 10 mm. No se observa lesiones óseas destructivas en el esqueleto torácico. Sonda de alimentación con extremo distal en estómago. Catéteres venosos centrales derecho e izquierdo con extremo distal en vena cava superior.

Impresión diagnóstica:
Sin evidencia de foco infeccioso de tórax. Enfermedad metastásica ya conocida, sin cambios. Signos de hipertensión pulmonar sin cambios.